Informe de TC de tórax

Hallazgos:
Árbol traqueo-bronquial principal permeable. Diminución de volumen de pulmón izquierdo. No se observan imágenes de condensación ni nódulos sospechosos. Atelectasias subsegmentarias en los segmentos medial del lóbulo medio, basal anterior del lóbulo inferior derecho y múltiples lingulares y del lóbulo inferior izquierdo. Tenues opacidades reticulares bibasales, mayores a izquierda, inespecíficas. Superficies pleurales y pericardio sin alteraciones. Corazón de tamaño normal. Grandes vasos mediastínicos de trayecto y calibre normales. Catéter venoso central yugular derecho, con el extremo distal en la unión cavo atrial. No se observan linfonodos mediastínicos aumentados de tamaño. Secuelas de fractura antiguas de los arcos anteriores de la quinta, sexta, séptima y octava costillas derechas y de los arcos posteriores de la undécima y duodécima costillas izquierdas.

Impresión diagnóstica:
Atelectasias subsegmentarias bilaterales, mayores a izquierda. Secuelas de fracturas costales múltiples bilaterales.